Informe de TC de tórax

Descripción de hallazgos:
Árbol traqueobronquial principal permeable. No se observa foco de condensación, pequeños nódulos en los segmentos apical y anterior del lóbulo superior derecho, miden 2 y 4 mm respectivamente, sin cambios respecto a estudio del noviembre de 2016 (imagen 69 y 97). Bandas parenquimatosas con material de sutura en lóbulo superior derecho y lóbulo inferior derecho. No se observan signos sugerentes de una enfermedad intersticial. No se identifica derrame pleural ni pericárdico. Corazón de tamaño normal. Grandes vasos mediastínicos de trayecto y calibre normales. Con algunas placas ateromatosas aórticas. No se identifican adenopatías mediastínicas ni hiliares. El estudio con ventana ósea no muestra lesiones destructivas o infiltrativas en el tórax. Fractura consolidada de la novena costilla derecha.

Impresión diagnóstica:
Cicatrices parenquimatosas en lóbulo superior derecho e inferior derecho sin cambios respecto estudio previo. Nódulos pulmonares superiores derechos sin cambios. Ateromatosis aórtica.